Hallazgos: Examen técnicamente adecuado, con buena opacificación de la arteria pulmonar y sus ramas. No se observan defectos de llene en el árbol arterial pulmonar compatibles con trombos. Tronco de la arteria pulmonar de 28 mm de diámetro. Cámaras cardiacas de tamaño conservado, con relación VD/VI < 1. Grandes vasos mediastínicos sin alteraciones significativas. Leve ateromatosis calcificada aórtico-coronaria. Linfonodo paratraqueal derecho inferior prominente. No se identifica derrame pleural. Pericardio fino. Las opacidades pulmonares en vidrio esmerilado bilaterales, extensas y difusas que comprometen todos los lóbulos pulmonares han progresado a condensaciones y vidrio esmerilado que impresiona de leve mayor extensión y de similar distribución que en el examen previo. Nódulo pulmonar de la língula de similares características que en estudio previo. Árbol traqueo-bronquial principal permeable. Esqueleto torácico sin lesiones traumáticas ni infiltrativas evidentes. En los segmentos visibles del abdomen se identifica gran quiste renal de aproximadamente 85 mm de diámetro en el tercio superior del riñón derecho.
Impresión diagnóstica: Examen sin evidencias de tromboembolismo pulmonar. Extensa neumonía multifocal con hallazgos típicos de COVID 19, con progresión de las opacidades pulmonares a condensaciones y vidrio esmerilado, con leve mayor extensión que en examen previo. Ateromatosis aórtico-coronaria. Quiste renal derecho.